Tomografía computada de tórax

Antecedentes:
Obs tromboembolismo pulmonar.

Hallazgos:
No se observan defectos de llene en el territorio vascular pulmonar que sugieran trombos. Tronco y arteria pulmonar de calibre conservado. Corazón de tamaño normal con relación VD - VI menor de 1. Aorta torácica trayecto y calibre normal. Tráquea y bronquios permeables. Parénquima pulmonar sin focos de condensación. Superficies pleurales normales.

Impresión:
Examen sin hallazgos sugerentes tromboembolismo pulmonar.